Informe de TC de tórax
Hallazgos: Tráquea y bronquios permeables, de calibre conservado. Parénquima pulmonar de estructura normal, sin focos de condensación. Opacidades periféricas de aspecto cicatricial en los lóbulos superiores. Nódulo de 6 mm en el lóbulo inferior derecho. No se observa derrame pleural. Grandes vasos del mediastino de trayecto y calibre conservado. Placas de ateroma en la pared aórtica, troncos supraaórticos y arterias coronarias. Corazón de tamaño normal. Pericardio sin alteraciones. Linfonodos hiliares y mediastínicos de tamaño normal. No se observan adenopatías supraclaviculares o axilares. No se observan lesiones óseas destructivas.
Impresión diagnóstica: Pequeño nódulo pulmonar derecho de naturaleza indeterminada. Arterio-esclerosis aórtica y coronaria.